Informe de TC de tórax
Hallazgos: Árbol traqueo-bronquial principal permeable. Pulmones adecuadamente insuflados, sin imágenes de condensación. Nódulo pulmonar de 4 mm en la língula (imagen 134). Nódulo de 3.5 mm en el segmento posterior del lóbulo superior derecho (imagen 91). Fino retículo subpleural bilateral. Atelectasias subsegmentarias bibasales. Superficies pleurales y pericardio sin alteraciones. Aumento de tamaño de la aurícula derecha. Grandes vasos mediastínicos de trayecto y calibre normales. Ateromatosis aórtica. No se observan linfonodos mediastínicos aumentados de tamaño. Esqueleto torácico sin lesiones traumáticas ni infiltrativas evidentes. Cambios degenerativos de la columna dorsal. Nódulo hipodenso en el istmo tiroideo. Dos imágenes hipodensas hepáticas de aspecto quístico de hasta 16 mm. Clips quirúrgicos en el lecho vesicular. Pequeña diafragmática posterior derecha con contenido adiposo.
Impresión diagnóstica: Nódulos pulmonares bilaterales inespecíficos. Reticulado subpleural bilateral inespecífico, que podría estar en contexto de una enfermedad pulmonar intersticial inicial. Dilatación de la aurícula derecha. Ateromatosis aórtica.